Tomografía computada de tórax

Hallazgos:
Árbol tráqueo bronquial principal permeable. No se observa focos de condensación. Se observan al menos 16 nódulos pulmonares pequeños bilaterales, de hasta 4 mm. Nódulo pulmonar de aspecto sospechoso en el segmento basal lateral del lóbulo inferior derecho, de 12mm. Engrosamiento peripulmonar, pleural y cisural irregular y nodular derecho, concéntrico asociado a disminución de volumen pulmonar, de aspecto neoplásico. Imagen tubular de trayecto circunferencial en el lóbulo inferior derecho que se continúa en la cisura mayor derecha. ¿Vascular? ¿Residual? Grandes vasos mediastínicos de calibre normal. Cámaras cardíacas de tamaño conservado. No se observa linfonodos mediastínicos aumentados de tamaño. Algunos linfonodos prevasculares de hasta 8mm en mediastino superior y de hasta 8mm en la porción visible del cuello. No se identifica derrame pleural ni pericárdico. Esqueleto óseo sin alteraciones relevantes.

Impresión:
Engrosamiento pleural derecho de aspecto neoplásico. Nódulos pulmonares bilaterales compatibles con implantes secundarios. Imagen tubular de trayecto circunferencial en el lóbulo inferior derecho que podría corresponder a una estructura vascular o cicactricial, sin cambios respecto a examen previo.